DESCRIPCIÓN DE HALLAZGOS: Árbol traqueo bronquial principal permeable. Parénquima pulmonar sin imágenes de condensación. Nódulo sólido de 3 mm en el segmento apical del lóbulo superior derecho, sin cambios respecto a examen anterior. Nódulo sólido de 2 mm en el segmento basal lateral del lóbulo inferior izquierdo, sin cambios respecto a examen anterior. Grandes vasos de trayecto y calibre conservado. Placas de ateroma en la pared aórtica. Linfonodos hiliares y mediastínicos de tamaño normal. Corazón de tamaño normal. Superficies pleurales y pericardica sin alteraciones. No se observa derrame pleural. Esqueleto torácico sin lesiones.
IMPRESIÓN: Nódulos pulmonares de naturaleza indeterminada sin cambios respecto a examen previo.